TC DE TÓRAX
HALLAZGOS: Examen técnicamente adecuado, buena opacificación de la arteria pulmonar y sus ramas. Defecto de llene central, parcialmente oclusivo de una rama subsegmentaria para el segmento basal anterior del lóbulo inferior derecho, compatible con trombo agudo. El tronco de la arteria pulmonar mide 27 mm. Cámaras cardíacas de tamaño conservado, con relación VD/VI <1. Algunas calcificaciones coronarias. Restantes grandes vasos mediastínicos de trayecto calibre habitual. Ateromatosis aórtica y supraórtico. Trombo de la vena yugular interna derecha impresiona de menor grosor y extensión, persiste insinuándose en vena braquiocefálica. Piccline derecho con extremo distal en vena cava superior. Reservorio de quimioterapia en la región pectoral derecha con extremo distal en vena cava superior. Adenopatía retrotraqueal, mediastínicas e hiliares sin cambios. Árbol traqueobronquial principal permeable. Mayor extensión y densidad de las opacidades en vidrio esmerilado y de los focos de condensación, que predominan en el pulmón derecho. Enfisema pulmonar sin cambios. Derrame pleural bilateral de leve mayor cuantía a derecha y de similar cuantía a izquierda. Resto del estudio sin cambios.
IMPRESIÓN: Tromboembolismo pulmonar agudo subsegmentario derecho, sin signos de sobrecarga de cavidades derechas. Trombo en la vena yugular interna de menor grosor y extensión. Mayor extensión y densidad de los focos de condensación y opacidades en vidrio esmerilado bilaterales. Resto del estudio sin variaciones significativas.